Hallazgos:
Árbol traqueo-bronquial principal permeable. No se observa focos de condensación. Nódulo parcialmente calcificado de 7 mm en segmento basal lateral del lóbulo inferior derecho (imagen 180), con leve retracción del parénquima adyacente, de aspecto cicatricial. Nódulo sólido de 4 mm en el segmento basal lateral del lóbulo inferior izquierdo (imagen 204) Leve enfisema pulmonar de predominio paraseptal. Quistes pulmonares en lóbulos inferiores. No se observa derrame pleural ni pericárdico. Corazón de tamaño normal. Tronco de arteria pulmonar aumentado de tamaño, midiendo 33 mm de diámetro. Placas calcificadas en aorta. No se observa linfonodos mediastínicos aumentados de tamaño. Signos de patología degenerativa multisegmentaria en columna torácica. No se observa patología ósea destructiva. Nódulo de la cabeza pancreática, que determina atrofia del parénquima pancreático y moderada dilatación de la vía biliar intra y extrahepática, concordante con diagnóstico de referencia. Nódulos hipodensos hepáticos de aspecto quístico.

Impresión diagnóstica:
Pequeño nódulo del lóbulo inferior izquierdo de naturaleza indeterminada. Enfisema pulmonar leve. Ateromatosis aórtica. Dilatación del tronco de la arteria pulmonar.